Descripción de hallazgos:
Árbol traqueo-bronquial principal permeable. Opacidades en vidrio esmerilado, imágenes de relleno alveolar y engrosamiento de los septos, que comprometen en forma continua los segmentos posterior del lóbulo superior derecho, lateral del lóbulo medio y superior del lóbulo inferior derecho. También se identifican imágenes de relleno y engrosamiento septal en la periferia de los segmentos basales posterior y lateral del lóbulo inferior derecho. Leve derrame pleural derecho. Campo pulmonar izquierdo, sin imágenes de condensación ni derrame pleural. Adenopatías paratraqueales inferiores e hiliares derechas y subcarinales de hasta 15mm. Corazón aumentado de tamaño. Calcificaciones coronarias. Grandes vasos mediastínicos de trayecto y calibre normales. Algunas placas ateromatosas calcificadas en aorta. Esqueleto torácico sin lesiones traumáticas ni destructivas.

Impresión diagnóstica:
Opacidades en vidrio esmerilado y de relleno alveolar pulmonares derechas, asociadas a adenopatías paratraqueales e hiliares derechas y subcarinales, que pueden ser de origen neoplasico o menos posiblemente compromiso inflamatorio infeccioso. Se sugiere estudio dirigido o controlar su evolución. Leve derrame pleural derecho. Ateromatosis aórtica y de vasos coronarios.